Descripción de hallazgos: Árbol traqueo-bronquial principal permeable. Foco de condensación masiforme en los segmentos superior y basales lateral y posterior del lóbulo inferior derecho con algunas cavitaciones en su espesor. En el aspecto inferior de este se identificada una imagen nodular de 25 mm. Se identifican al menos otros dos nódulos confluentes en el segmento superior del lóbulo inferior izquierdo de aproximadamente 10 mm. No se observa derrame pleural. Corazón de tamaño normal. Ateromatosis coronaria. Grandes vasos mediastínicos de trayecto y calibre normales. Calcificaciones parietales aórticas. No se observa linfonodos mediastínicos aumentados de tamaño. No se aprecia lesiones óseas traumáticas ni destructivas. Puente óseo entre 1er y 2do arcos costales derechos. Signos de daño hepático crónico y ascitis moderada.
Impresión: Foco de condensación del lóbulo inferior derecho cavitado y nódulos pulmonares de lóbulos inferiores, que pueden ser de origen infeccioso o neoplásico. Ateromatosis aortocoronaria.